TOMOGRAFÍA COMPUTADA DE TÓRAX

ANTECEDENTES:
Disección aórtica con hematoma intramural de la aorta ascendente. Se cuenta con tomografía de marzo para comparar.

HALLAZGOS:
Aorta ascendente de trayecto y calibre conservado. Mide 32 mm en la región tubular. Persiste un flap de disección que se extiende desde el cayado aórtico hasta la aorta abdominal infrarrenal. Compromete los troncos supraaórticos al igual que en estudio previo. El tronco braquiocefálico derecho se observa dilatado, mide 18 mm y media de 16 mm. Dilatación de la arteria subclavia en su región proximal, mide 19 mm y medía 17 mm. El lúmen falso en la aorta torácica se observa parcialmente trombosado. La aorta torácica descendente presenta leve mayor calibre en la región media, medía 29 mm y actualmente mide 31 mm. La aorta abdominal no presenta cambios significativos de calibre, mide hasta 25 mm. Estenosis de la aorta abdominal en el sitio unión con la prótesis infrarrenal, sin cambios. No se observan signos de complicación a este nivel. Circulación pulmonar conservada. Corazón de tamaño normal. Hígado sin lesiones focales. Vesícula y vía biliar normales. Páncreas de morfología y tamaño normal. Pequeños granulomas calcificados en el bazo. Glándulas suprarrenales normales. Quistes corticales renales bilaterales de hasta 8 cm, sin cambios. Vejiga distendida, de pared engrosada, con una pequeña burbuja en su interior. En el tubo digestivo no se observan engrosamientos parietales o dilatación. Filtro de vena cava inferior. Hernia de pared abdominal, sin signos de complicación.

IMPRESIÓN:
Control disección aórtica, con persistencia de flap disección desde el cayado aórtico, sin signos de complicación actual. Trombosis parcial del falso de la aorta torácica. Leve aumento de calibre de la aorta descendente al comparar con estudio anterior. Dilatación del tronco braquiocefálico derecho y arteria subclavia derecha. Estenosis de aorta abdominal infrarrenal, sin cambios.